Antecedentes clínicos: Mielofibrosis. Tratamiento inmunosupresor. Foco de condensación derecho. Obs neumonía cavitada.
Descripción de hallazgos: Tráquea y bronquios permeables. Aumento atenuación en vidrio esmerilado y leve relleno alveolar en el lóbulo superior, lóbulo medio y lóbulo inferior derecho de distribución central, que debe corresponder a la evolución de una neumonía. No se observa cavitación u otra lesiones parenquimatosas. No hay nódulos sospechosos. Superficies pleurales normales, sin derrame. Aorta torácica de arteria pulmonar de calibre conservado. Placas de ateroma calcificadas en la pared aórtica. Corazón de tamaño normal. Leve cantidad de líquido pericárdico. No se observan linfonodos mediastínicos o hiliares aumentados de tamaño. Se observan adenopatías cervicales y/o axilares. Circulación colateral por la pared torácica derecha que sugiere una estenosis de la vena subclavia. Compromiso infiltrativo difuso de la estructura ósea y lesiones líticas en cuerpos vertebrales dorsales.
Impresión: Focos de vidrio esmerilado y relleno alveolar pulmonar derecho que sugiere la evolución de una neumonía. Leve derrame pericárdico.